TC de tórax

Descripción de hallazgos:
Examen limitado por artefacto por movimiento respiratorio, lo que disminuye la calidad de imagen. Vía aérea principal permeable. Persiste compromiso alveolar perihiliar del pulmón derecho y del lóbulo inferior derecho, de similar extensión que en examen previo. No han aparecido nuevos focos de condensación . Se ha hecho evidente un nódulo sólido de 6 mm en el segmento anterior del lóbulo superior izquierdo (imagen 107) y otro más pequeño de 4 mm en el segmento apicoposterior del mismo lóbulo (imagen 98). Leve enfisema pulmonar paraseptal. Discreto engrosamiento septal subpleural bilateral sin cambios. No se observa derrame pleural. Nódulo tiroideo hipodenso derecho pequeño. Grandes vasos mediastínicos permeables y de calibre conservado. Corazón de tamaño normal. No se observa derrame pericárdico. Nódulo de partes blandas subcarinal, que mide 29 mm en el eje mayor, hipodenso, similar a estudio previo. No se observan lesiones óseas infiltrativas.

Impresión:
Estabilidad del nódulo del pulmón derecho y de la adenopatía subcarinal. Aparición de dos pequeños nódulos pulmonares en el lóbulo superior izquierdo, de naturaleza indeterminada. Leve enfisema pulmonar. Nódulo tiroideo derecho.